HALLAZGOS:
Vía aérea principal permeable. No se observa condensaciones ni nódulos pulmonares mayores de 5 mm. No se observa derrame pleural. Grandes vasos mediastínicos permeables y de calibre normal. Corazón de tamaño normal. No se observa adenopatías. Esqueleto torácico sin lesiones destructivas.

IMPRESIÓN:
Sin evidencias de diseminación secundaria.